Hallazgos: Árbol traqueo-bronquial principal permeable. No se observa focos de condensación ni nódulos de carácter sospechoso. Los dos nódulos adyacentes a la cisura mayor izquierda de 2 mm (imagen 120) y 7 mm (imagen 131), con el aspecto de linfonodos intrapulmonares, no presentan cambios. Mínimo enfisema paraseptal en el LSD, sin cambios. Superficies pleurales sin alteraciones. Corazón de tamaño normal. Calcificaciones en la válvula aórtica. No se observa derrame pericárdico. Grandes vasos mediastínicos de calibre y trayecto normales. Placas de ateroma calcificadas en el arco aórtico. No se identifica adenopatías mediastínicas, hiliares ni axilares. Esqueleto torácico sin lesiones traumáticas ni infiltrativas evidentes. Quistes renales, sin cambios.
Impresión: Mínimo enfisema pulmonar. Ateromatosis aórtica.